Tomografía computada de tórax
Descripción de hallazgos: Examen limitado con importantes artefactos de movimiento respiratorios. Tráquea y bronquios de calibre normal, permeables. Bandas atelectásicas segmentaria de segmentos basal posterior y anteromedial del lóbulo inferior izquierdo, así como en segmento lingular inferior. Mosaico de perfusión difuso pulmonar bilateral. Algunos tapones mucosos bronquiales bilaterales. Pequeño nódulos centrolobulillares bilaterales con densidad en vidrio esmerilado. No se identifican áreas de condensación. Pequeños granulomas calcificados pulmonares bilaterales de 2 mm. Leve derrame pleural izquierdo. Importante cardiomegalia a expensas de dilatación de todas las cavidades, mayor en VI y ambas aurículas. Calcificaciones en arterias coronarias. Leve derrame pericárdico. Arteria pulmonar dilatada de 40 mm. Aorta de calibre normal, con placas de ateroma calcificadas en las paredes. Tronco vasculares supraaórticos con calcificaciones parietales. No se identifican adenopatías en mediastino. Esófago desplazado por crecimiento auricular izquierdo. Marcapaso pectoral izquierdo con electrodos en posición apical del VD. No se identifican lesiones óseas destructivas. Cambios degenerativos de la columna dorsal.
Impresión: Enfermedad la vía aérea pequeña en evolución. Importante cardiomegalia. Leve derrame pericárdico. Dilatación de la arteria pulmonar, probablemente determinado por fenómenos de hipertensión pulmonar. Ateromatosis aortocoronaria y de tronco vasculares supraaórticos. Banda atelectásica en lóbulo inferior izquierdo. Mínimo derrame pleural izquierdo asociado.